TC de tórax
Hallazgos: Examen técnicamente adecuado, con buena opacificación de la arteria pulmonar y sus ramas. No se observan defectos de llene en el árbol arterial pulmonar compatibles con trombos. Tronco de la arteria pulmonar de 24 mm de diámetro. Cámaras cardiacas de tamaño aumentado, con relación VD/VI < 1. Reflujo del medio de contraste hasta las venas hepáticas, hallazgo que puede estar en contexto de insuficiencia cardíaca derecha. Grandes vasos mediastínicos sin alteraciones. No se observan linfonodos mediastínicos aumentados de tamaño. Superficies pleurales y pericardio sin alteraciones. Derrame pleural bibasal, mayor a derecha. Árbol traqueo-bronquial principal permeable. Arquitectura pulmonar conservada, sin imágenes de condensación ni nódulos sospechosos. Atelectasia parcial del LM, segmentos basales del LID y segmentos basales del LII. Lesiones mixtas multisegmentarias en los cuerpos vertebrales, compatibles con metástasis de primario conocido. Incidentalmente se aprecia un quiste hepático en el segmento IVa.
Impresión: Examen sin evidencias de tromboembolismo pulmonar. Leve Derrame pleural izquierdo y moderado a derecha. Metástasis óseas. Atelectasia parcial del LM y lóbulos inferiores. Cardiomegalia, con signos de insuficiencia cardíaca derecha. Quiste hepático derecho.